TC de tórax
Antecedentes clínicos: Limitación crónica al flujo aéreo, ex tabáquico.
Hallazgos: Vía aérea principal permeable. No se observa focos de condensación ni nódulos pulmonares sospechosos. Nódulo calcificado en la língula, benigno. Superficie pleural lisa, sin derrame. Arteria pulmonar en rango límite superior, mide 30 mm de diámetro. Restantes vasos mediastínicos de calibre conservado. Corazón de tamaño normal, sin derrame pericárdico. No se observa adenopatías mediastínicas, hiliares ni axilares. Tiroides difusamente aumentada de tamaño. Esqueleto torácico sin lesiones destructivas.
Impresión diagnóstica: Bocio difuso.